TC de tórax

Hallazgos:
Arbol tráqueo bronquial principal permeable. No se observa linfonodos mediastínicos aumentados de tamaño. Estructuras vasculares y mediastínicas sin alteraciones. Cateter de quimioterapia subclavio izquierdo con su extremo distal en vena cava superior. Se contrastan varios vasos colaterales tributarios de la vena cava superior, posiblemente por algún grado de obstrucción al flujo a través del tronco venoso braquiocefalico izquierdo. Insuflación pulmonar adecuada. No se identifican nódulos pulmonares. Cámaras cardíacas de tamaño normal.

Impresión:
Examen sin hallazgos sugerentes de compromiso intratorácico de su enfermedad de base.